Hallazgos: Síndrome febril. Sarcoma de Ewing. Hallazgos. Tráquea bronquios principales permeables. Estructuras vasculares mediastínicas de trayecto y calibre normales. No se observa linfonodos mediastínicos aumentados de tamaño. Pequeños focos de condensación lobulillares en el lóbulo medio y ambos lóbulos inferiores. Tenues densidades centrolobulillares bilaterales distribuidas predominantemente en lóbulos superiores. No se observa derrame pleural. Cámaras cardíaca de tamaño normal. Pericardio fino. Catéter subclavio izquierdo con su extremo distal en atrio derecho. Signos sugerentes de trombosis crónica del tronco venoso braquiocefálico izquierdo.
Impresión diagnóstica: Focos de condensación compatibles con patología inflamatoria infecciosa.